Hallazgos:
Árbol tráqueo bronquial permeable. Parénquima pulmonar de volumen y arquitectura conservados, mínimo enfisema paraseptal en lóbulos superiores. No se identifica foco de condensación ni nódulos sospechosos. No se observan engrosamientos ni derrame pleural. Corazón de tamaño normal. Grandes vasos del mediastino de calibre normal, permeables. No observo adenopatías mediastínicas. Esqueleto torácico sin alteraciones significativas.

Impresión:
Mínimo enfisema pulmonar.